Informe de TC de tórax
Hallazgos: Árbol tráqueo-bronquial principal permeable. Engrosamiento difuso de las paredes bronquiales, especialmente bronquio del lóbulo superior derecho, que disminuye su lumen, mayor que estudio previo. Han aparecido pequeñas imágenes de relleno alveolar en los segmentos apical del lóbulo superior derecho y segmento medial del lóbulo medio. Intersticio axial y periférico engrosado bilateral con áreas de vidrio esmerilado distribuidos en parche. Mayor atelectasia pasiva de lóbulo inferior derecho secundario a mayor derrame ipsilateral. Ha aparecido leve derrame pleural izquierdo. No observo alteraciones en el pericardio. Cardiomegalia. Grandes vasos mediastínicos de trayecto y calibre conservados. Calcificaciones en válvula aórtica, coronarias, arco aórtico y aorta descendente. Linfonodos mediastínicos sin cambios. Compromiso osteolítico difuso, concordantes con diagnóstico de referencia, con algunas fracturas costales izquierdas en evolución.
Impresión diagnóstica: Signos de edema pulmonar. Pequeños focos de relleno alveolar derechos que pueden ser de origen inflamatorio-infeccioso. Moderado derrame pleural derecho y leve derrame pleural izquierdo. Resto de estudio sin cambios.